Tomografía computada de tórax
Antecedentes clínicos: Cáncer de vejiga. Se cuenta con examen previo del 7-02-19.
Hallazgos: Árbol traqueobronquial principal permeable. Engrosamiento difuso de las paredes bronquiales. No se identifica focos de condensación pulmonar. Vidrio esmerilado bilateral periférico, de mayor cuantía que en examen previo, sin un claro gradiente ápico basal. No se observa bronquiectasias o bronquiolectasias por tracción ni panal. Pequeños nódulos pulmonares sólidos bilaterales, los más grandes de 5 mm en la língula y en el lóbulo medio, sin cambios respecto estudio previo (imagen 154, serie 2 y imagen 200, serie 2). El pericardio y las superficies pleurales no presentan alteraciones. Corazón de tamaño normal. Ateromatosis calcificada en vasos coronarios y arco aórtico. Grandes vasos mediastínicos de calibre y trayecto normales. Tronco de la arteria pulmonar con un diámetro de 29 mm. No se observa linfonodos mediastínicos aumentados de tamaño. Fractura antigua en el noveno arco costal posterior derecho. No se observa otras lesiones óseas traumáticas o destructivas.
Impresión: Enfermedad pulmonar intersticial difusa con patrón indeterminado, mayor que en estudio previo. Considerar toxicidad por fármacos. Pequeños nódulos pulmonares bilaterales indeterminados, sin cambios respecto a estudio previo. Ateromatosis calcificada aortocoronaria.